TC de tórax

Hallazgos:
Examen técnicamente adecuado, con buena opacificación de la arteria pulmonar y sus ramas. No se observa defectos de llene en el árbol arterial pulmonar compatibles con trombos. Tronco de la arteria pulmonar de 28 mm de diámetro. Corazón de tamaño conservado. Relación VD/VI < 1. Ateromatosis calcificada de arterias coronarias. Pericardio sin alteraciones. Vena cava superior izquierda persistente drenando a seno coronario, como variante anatómica. No se observa vena innominada. Ateromatosis parcialmente calcificada de la aorta, con extensión a la arteria subclavia izquierda con placa de ateroma aparentemente vulnerable en el origen de la arteria vertebral izquierda. No se observa adenopatías mediastínicas. Adenopatías cervicales bajas de 12 mm a derecha. Engrosamiento pleural apical derecho. Árbol traquebronquial principal permeable. Engrosamiento septal y vidrio esmerilado bilaterales de predominio las porciones declive. Algunos focos de condensación parcheados peribroncovasculares en los lóbulos inferiores, en el segmento posterior del lóbulo superior derecho y otros pequeños en el lóbulo superior izquierdo. Mínimo derrame pleural bilateral. Esqueleto torácico sin lesiones.

Impresión:
Estudio sin evidencias de tromboembolismo pulmonar. Algunos signos de edema pulmonar. Focos de condensación laterales, que pueden ser de origen inflamatorio - infeccioso. Lineal mínimo derrame pleural bilateral. Pequeñas adenopatías cervicales inferiores derechas. Vena cava superior izquierda persistente. Ateromatosis aortocoronaria.